Informe de TC de tórax
Hallazgos: Vía aérea principal permeable. No se observa focos de condensación. Han regresado casi completamente los focos de vidrio esmerilado bilaterales. Se ha hecho evidente un nódulo sólido en el segmento superior del lóbulo inferior derecho de 4 mm de diámetro (imagen 185) y han aparecido dos nódulos en el segmento lingular de 6 y 4 mm de diámetro, ambos sólidos (imágenes 150 y 146). Leve derrame pleural derecho, con un componente cisural, sin signos de loculación, de menor cuantía. A izquierda no se observa derrame pleural. Corazón de tamaño normal. Grandes vasos mediastínicos de trayecto y calibre normales. Ateromatosis cálcica aórtica, con placas hipodensas de superficie ulcerada en la aorta descendente proximal. Calcificaciones en arterias coronarias y troncos supraaórticos. Reservorio de quimioterapia en el plano subcutáneo de la región pectoral derecha con extremo distal del catéter en la vena cava superior. Aumento de tamaño de los linfonodos paracardíacos derechos de 6 a 8 mm. Los restantes grupos nodales mediastínicos permanecen estables o han disminuido. Disminución de tamaño de los linfonodos hiliares bilaterales, a izquierda prácticamente han desaparecido. No se observa lesiones óseas traumáticas ni destructivas.
Impresión: Resolución de los focos de vidrio esmerilado bilaterales. Han aparecido algunos nódulos pulmonares en la língula y en el segmento superior del lóbulo inferior derecho, de naturaleza indeterminada. Disminución del derrame pleural derecho, actualmente es leve. Aumento de tamaño de las adenopatías paracardíacas derechas y disminución de tamaño de las adenopatías hiliares. Resto del estudio sin cambios significativos.